Descripción de hallazgos:
Árbol tráqueo-bronquial principal permeable. Engrosamiento bronquial bilateral. Grandes vasos mediastínicos de trayecto y calibre normal. Leve ateromatosis aórtica. Engrosamiento peribroncovascular, cisural y de los septos interlobulillares compatible con edema intersticial. Área mal definidas, con densidad en vidrio esmerilado, hacia la periferia de língula y LII. Leve derrame pleural bilateral. No se observa linfonodos mediastínicos aumentados de tamaño. Cardiomegalia a con crecimiento de biauricular y de ventrículo izquierdo. Catéter venoso con extremo distal en aurícula derecha. Incidentalmente lesión hipodensa de aspecto quístico en el bazo.

Impresión diagnóstica:
Cardiomegalia. Signos de edema pulmonar. Opacidades en vidrio esmerilado en segmento lingular y LII, puede corresponder a edema pulmonar alveolar o compromiso infeccioso. Se sugiere control. Leve derrame pleural bilateral Ateromatosis aórtica.